Informe de TC de tórax
Descripción de hallazgos: Árbol tráqueo-bronquial principal permeable. Grandes vasos mediastínicos de calibre y trayecto habituales. Patrón intersticial caracterizado por panalización de predominio periférico, bilateral, que se distribuye con gradiente cráneo-caudal, asociado a retículo intralobulillar, bronquiectasias y bronquiolectasias por tracción y tenue vidrio esmerilado. Algunas opacidades nodulares pulmonares sólidas bilaterales, destacando las ubicadas en los segmentos basales bilaterales de los lóbulos inferiores, de 13 mm a derecha (imagen 248) y de 12 mm a izquierda (imagen 244). Escasos elementos de enfisema pulmonar bilateral en lóbulos superiores. Material de sutura en la periferia del pulmón derecho. Calcificaciones puntiformes periféricas en la base pulmonar derecha. No se observa derrame pleural ni pericárdico. Adenopatías hiliar derecha y mediastínica subaórtica de hasta 11 mm. Corazón de tamaño normal. Ateromatosis calificada aórtica, en el origen de arteria subclavia izquierda y arterias coronarias. No se observa lesiones óseas torácicas traumáticas ni destructivas.
Impresión: Enfermedad pulmonar intersticial difusa con fibrosis, con patrón consistente con UIP. Nódulos pulmonares bilaterales de naturaleza indeterminada, que se sugiere controlar. Adenopatías hiliar derecha y subaórtica, inespecíficas. Escaso enfisema pulmonar bilateral. Ateromatosis calificada aórtica, de troncos supraaórticas y coronaria.